Informe de TC de tórax

Hallazgos:
Árbol traqueo-bronquial principal permeable. Banda atelectásicas bibasales. Pulmones sin imágenes de condensación. Nódulo sólido de 4 mm en el segmento lateral del LID (imagen 155) y de 4 mm en el segmento lateral de lóbulo medio (imagen 127)., que no han variado, no se observa nuevos nódulos. Superficies pleurales y pericardio sin alteraciones. Corazón de tamaño normal. Grandes vasos mediastínicos de trayecto y calibre normales. No se observan linfonodos mediastínicos aumentados de tamaño. Esqueleto torácico sin lesiones traumáticas ni infiltrativas evidentes.

Impresión:
Nódulos pulmonares, de comportamiento benigno.